TC de tórax
Descripción de hallazgos: Árbol tráqueo-bronquial principal permeable. Grandes vasos mediastínicos de trayecto y calibre normal. Aumento de atenuación en vidrio esmerilado, engrosamiento reticular intralobulillar asociado a bronquiolectasias por tracción, en ambos pulmones, de predominio periférico y basal. Se observa discreta disminución del componente de atenuación en vidrio esmerilado. Nódulo calcificado en segmento basal anterior del LID, sin variaciones No se observa derrame pleural. No se observa linfonodos mediastínicos aumentados de tamaño. Corazón de tamaño normal. Circulación colateral periesofágica inferior sin variaciones. Signos de daño hepático crónico asociado a esplenomegalia y circulación colateral.
Impresión: Enfermedad pulmonar intersticial compatible con NSIP, con menor compromiso que en estudio previo. Signos de daño hepático crónico asociado a circulación colateral periesofágica e intraabdominal.